Descripción de hallazgos: Árbol traqueo-bronquial principal permeable. Divertículo traqueal posterolateral derecho sin variación. No se observan imágenes de condensación. Opacidades reticulares periféricas con bronquiectasias por tracción, algunas áreas de panalización y vidrio esmerilado más acentuado hacia las bases, sin variación significativa. Al comparar con estudio anterior se observa leve aumento de retículo y en vidrio esmerilado en las bases pulmonares. Leve enfisema paraseptal y centrolobulillar bilateral sin cambios. No se identifican nódulos pulmonares sospechosos. Corazón de tamaño normal. Ateromatosis aortocoronaria sin variación. Tronco de la arteria pulmonar de 34 mm de diámetro. No se observan linfonodos mediastínicos sin cambios. Leve espondilosis dorsal sin cambios. No se observan lesiones de aspecto agresivo en el esqueleto torácico. Resto del estudio sin cambios.
Impresión diagnóstica: Enfermedad pulmonar intersticial fibrosante con signos de leve progresión respecto a estudio previo. Leve enfisema paraseptal y centrolobulillar bilateral sin variación. Dilatación del tronco de la arteria pulmonar. Resto del estudio sin cambios.